TC de tórax
Descripción de hallazgos: Examen técnicamente adecuado, con buena opacificación del tronco arterial pulmonar y sus ramas. No se identifican defectos de llene del árbol arterial pulmonar sugerentes de trombo. El tronco de la arteria pulmonar mide 29 mm. Corazón de tamaño normal, con relación VD/VI menor a 1. Grandes vasos mediastínicos de trayecto y calibre normales, permeables. No se identifican linfonodos mediastínicos e hiliares aumentados de tamaño. Tráquea y bronquios principales permeables. No se observan focos de condensación pulmonar ni nódulos pulmonares sospechosos. Pequeño nódulo pulmonar de 2 mm en el segmento superior del lóbulo inferior derecho (imagen 167). Atelectasias subsegmentarias bibasales y en língula. Pleura y pericardio sin alteraciones. Esqueleto óseo torácico sin lesiones traumáticas ni de aspecto agresivo.
Impresión: Examen sin evidencia de tromboembolismo pulmonar. Pequeño nódulo pulmonar lóbulo inferior derecho, inespecífico.